DESCRIPCIÓN DE HALLAZGOS: Vía aérea principal permeable. No se observa focos de condensación. Pequeños nódulos de 3 mm en el segmento basal posterior del lóbulo inferior derecho y de 2 mm subpleural en el segmento basal lateral del lóbulo inferior izquierdo (imagen 233 y 232). Superficie pleural lisa, sin derrame. Grandes vasos mediastínicos permeables y de calibre conservado. Vena cava superior izquierda persistente drenando seno coronario, como variante anatómica. No se observa vena innominada. Escasas placas de ateroma parietales aórticas parcialmente calcificadas. Corazón aumentado de tamaño en forma global, no se observa derrame pericárdico. Linfonodos mediastínicos menores de 10 mm. Marcapasos en hemitórax derecho con extremos de electrodos en aurícula y ventrículo derechos. Alambres de esternotomía continuos. Esqueleto torácico sin lesiones infiltrativas. Fusión de los cuerpos vertebrales T2 y T3.
IMPRESIÓN: Pequeños nódulos pulmonares bibasales, de naturaleza indeterminada. Cardiomegalia. Ateromatosis aórtica. Vena cava superior izquierda persistente.